TC de tórax
Hallazgos: Árbol traqueo-bronquial principal permeable. Pulmones adecuadamente insuflados. Leve opacidades en vidrio esmerilado periféricas en los segmentos basal posteriores lóbulo inferior y posterior del lóbulo superior izquierdos. Atelectasias lineales bibasales bilaterales. No se observa derrame pleural y pericardio sin alteraciones. Corazón de tamaño normal. Grandes vasos mediastínicos de trayecto y calibre normales. Tronco de la arteria pulmonar de 26 mm de diámetro. Linfonodo aumentado de tamaño de 16 mm prevascular. No se observan otros linfonodos mediastínicos aumentados de tamaño. Fracturas costales del cuarto arco costal posterior levemente desplazada hacia inferior 5 mm y fractura no desplazada del quinto arco costal posterior.
Impresión: Fracturas costales izquierdas. Leve opacidades en vidrio esmerilado en los segmentos basal posterior y posterior del lóbulo superior izquierdos probablemente, sugerente contusión pulmonar. Adenopatía mediastinica prevascular.